HALLAZGOS:
Árbol tráqueo-bronquial principal permeable. Como variante anatómica se observa vena cava superior izquierda persistente. Enfisema centrolobulillar y paraseptal de predominio superior, con bulas apicales. Opacidad lineal de aspecto cicactricial en segmento apical LSD con calcificaciones en su espesor y bronquiectasias por tracción. Opacidad lineal de aspecto cicactricial en segmento apicoposterior del LSI de similares características. Pequeños nódulos pulmonares adosados a la superficie pleural en el lobulo inferior izquierdo, con aspecto de linfonodos intrapulmonares. Dos nódulos solidos periféricos de 6 mm y 4 mm de diámetro en el lóbulo inferior izquierdo (imagen 228 y 143 respectivamente). Placa pleural derecha calcificada. No se observa derrame pleural. No se observan linfonodos mediastínicos aumentados de tamaño. Corazón de tamaño normal. Ateromatosis aórtica. Imágenes hipodensas renales derechas de aspecto quístico. Suturas de esternotomía.

IMPRESIÓN:
Enfisema pulmonar. Placa pleural derecha calcificada. Ateromatosis aórtica. Quistes renales derechos. Nódulos pulmonares de carácter indeterminado.